TC DE TÓRAX

HALLAZGOS:
Catéter venoso yugular derecho con extremo distal en vena cava superior. Árbol traqueo-bronquial principal permeable, con tubo endotraqueal bien posicionado a 50 mm carina. Paredes bronquiales engrosadas. Opacidad pulmonar focal periférica de 12 mm en el segmento lateral del lóbulo medio. Nódulo en vidrio esmerilado apical derecho de 6 mm. Derrame pleural bilateral leve mayor a izquierda, asociado a atelectasias bibasales. Corazón de tamaño normal. Leve derrame pericárdico. Calcificaciones coronarias. La aorta ascendente se encuentra aumentada de calibre hasta 51 mm y el cayado aórtico mide 32 mm. Calcificaciones parietales aórticas y en ramas supra-aórticas. Tronco arteria pulmonar de calibre normal. Bocio mayor a derecha No se observan linfonodos mediastínicos aumentados de tamaño. Esqueleto torácico con cambios degenerativos, sin lesiones traumáticas ni infiltrativas evidentes. Lesiones hipodensas en hígado y riñones de aspecto quístico. Leve cantidad de líquido libre peritoneal. Aumento de densidad del tejido adiposo subcutáneo de la pared toracoabdominal compatible con edema. Tubo enteral con extremo subdiafragmático.

IMPRESIÓN:
Derrame pleural bilateral leve asociado a atelectasias bibasales. Nódulo en vidrio esmerilado en el lóbulo superior derecho y opacidad pulmonar focal en el lóbulo medio. Aneurisma de aorta ascendente. Leve ascitis y leve derrame pericárdico. Ateromatosis aórtica y coronaria.